TC de tórax
Hallazgos: Corazón y vasos del mediastino de calibre y trayecto conservados. No se demostró adenopatías mediastínicas. Reservorio de quimioterapia en pared torácica superior izquierda con extremo distal del catéter en vena cava superior. Tráquea, vía aérea central permeables, de calibre conservados. Pulmones de volumen y arquitectura normal. Nódulos de 3 y 4 mm en LII (imagen 105, 107). No se demostró lesiones óseas. No hay derrame pleural, ni pericárdico.
Impresión diagnóstica: Pequeños nódulos pulmonares de naturaleza indeterminada.